Hallazgos: Vía aérea principal permeable. Tubo endotraqueal a 3.7 mm de la carina. Moderado derrame pleural bilateral, simétrico Condensación y atelectasia en ambos lóbulos inferiores, asociado al derrame, con broncograma aéreo a izquierda y broncograma mucoso derecha, sin factor obstructivo visible. Grandes vasos mediastínicos de trayecto y calibre normal. Aorta ascendente mide 33 mm. Algunas placas aórticas hipodensas. Tronco de arteria pulmonar mide 25 mm a 3 cm de la bifurcación. Linfonodos mediastínicos levemente aumentados de tamaño. Corazón de tamaño normal. Leve derrame pericárdico. Tubo o sonda enteral visible sólo en su extremo distal a nivel de L1. Cambios post quirúrgicos en esófago distal.
Impresión diagnóstica: Derrame pleural bilateral. Condensación y atelectasia en los lóbulos inferiores. Aterosclerosis aórtica.